HALLAZGOS: Árbol tráqueo-bronquial principal permeable. Pulmones sin imágenes de condensación. Nódulo sólido de contornos irregulares de 5 mm ubicado en el segmento superior del LID (imagen 167, serie 8), sin cambios. No se observan otros nódulos. Atelectasias subsegmentarias en segmentos basales de los lóbulos inferiores. Superficies pleurales y pericardio sin alteraciones. Corazón de tamaño normal. Grandes vasos mediastínicos de calibre normal. Aorta elongada con ateromatosis aórtica y de troncos supraaórticos. Leve dilatación de arterias bronquiales de hasta 3 mm, sin cambios. No se observa linfonodos mediastínicos ni hiliares aumentados de tamaño. Esqueleto torácico sin lesiones infiltrativas evidentes.
IMPRESIÓN: Nódulo pulmonar derecho sin cambios. Resto sin cambios significativos.